Tomografía computada de tórax
Descripción de hallazgos: Numerosas lesiones pulmonares bilaterales, sólidas y en vidrio esmerilado, de formas irregulares. Se observa crecimiento de una lesión del vértice del pulmón izquierdo de 1.7 cm a 2..4 cm. Otra lesión del lóbulo superior izquierdo que medía 1.5 cm, actualmente mide 1.9 cm y su densidad ha aumentado claramente. Una lesión periférica del segmento apical del lóbulo superior derecho ha aumentado de 0.7 cm a 1.2 cm. Las dos grandes lesiones del lóbulo superior derecho, de aproximadamente 5.7 y 6 cm no presentan variaciones significativas. Los restantes nódulos pulmonares en su mayoría no presentan cambios significativos. No se observan linfonodos mediastínicos aumentados de tamaño. Las estructuras vasculares mediastínicas no presentan alteraciones. No se observa derrame pleural.
Impresión: Control de enfermedad pulmonar neoplásica diseminada. Se observa aumento de tamaño de algunas lesiones pulmonares en los segmentos mencionados.